Tomografía computada de tórax
Hallazgos: Árbol traqueo-bronquial principal permeable, con algunas secreciones endobronquiales. Leve engrosamiento bilateral de las paredes bronquiales. Parénquima pulmonar sin imágenes de condensación. Resolución de la lesión paramediastinica del segmento basal medial del LID, persistiendo alguna finas opacidades en banda de aspecto residual. Nódulo en vidrio esmerilado del segmento apical del LSD, de 5 mm, sin variaciones. Bandas atelectásica subsegmentarias bibasales. Corazón de tamaño normal. Stent coronario. No se observa derrame pericárdico. Grandes vasos mediastínicos de trayecto y calibre normales No se observan linfonodos mediastínicos aumentados de tamaño. Algunos linfonodos mediastínicos calcificados. No se observa derrame pleural. Esqueleto torácico sin lesiones óseas destructivas. Hemangiomas en los cuerpos vertebrales de T4 y T9.
Impresión diagnóstica: Resolución de la lesión basal medial del LID. Nódulo pulmonar subsólido derecho estable en tamaño.